Tomografía computada de tórax
Hallazgos: Examen técnicamente adecuado con suficiente atenuación del contraste a nivel del tronco de la arteria pulmonar. No se observa defectos de llene sugerentes de trombo. El tronco de la arteria pulmonar mide 20 mm. Cámaras cardiacas de tamaño normal, la relación VD/VI es menor a 1. Grandes vasos mediastínicos de trayecto y calibre normal. Leve ateromatosis de aorta descendente. No se observan linfonodos mediastínicos de más de 10 mm de diametro. Superficies pleurales y pericárdicas sin alteraciones. Vía aérea principal permeable. Pequeñas bandas atelectasicas bibasales. No se observan imágenes de condensación, nódulos mayores a 4 mm, ni derrame pleural. Escasas imágenes de enfisema paraseptal. Esqueleto torácico sin lesiones destructivas.
Impresión diagnóstica: Examen sin evidencias de tromboembolía pulmonar.